TC de tórax

Hallazgos:
Vía aérea principal permeable, con algunas secreciones en el bronquio fuente izquierdo y bronquio para el lóbulo medio. Escasas bronquiectasias cilíndricas en los lóbulos inferiores. No se observa focos de condensación. Opacidades en vidrio esmerilado de distribución parcheada de predominio peribroncovascular en todos los lóbulos, con mayor compromiso del lóbulo superior derecho. Mínimo enfisema pulmonar paraseptal. No se identifica nódulos de aspecto sospechoso. Nódulo subpleural de 7 mm en el segmento superior del lóbulo inferior izquierdo, ovalado, posiblemente corresponda a linfonodo intrapulmonar. No se observa derrame pleural. Grandes vasos mediastínicos permeables y de calibre conservado. Placas de ateroma parcialmente calcificadas en aorta y troncos supraaórticos. Corazón de tamaño normal. Calcificación en el plano valvular aórtico y arterias coronarias. No se observa derrame pericárdico. No se observa adenopatías ni lesiones óseas infiltrativas.

Impresión:
Enfermedad pulmonar difusa no fibrosante, con predominio de vidrio esmerilado, pudiera ser de origen inflamatorio. Indispensable controlar. Leve enfisema pulmonar. Escasas bronquiectasias bibasales. Ateromatosis aortocoronaria.